TOMOGRAFÍA COMPUTADA DE TÓRAX

DESCRIPCIÓN DE HALLAZGOS:
Árbol traqueo-bronquial principal permeable. Atelectasias subsegmentarias de los segmentos basales posteriores. No se observan imágenes de condensación. Nódulo de 4 mm subpleural en lóbulo superior derecho (imagen 80). Nódulos en lóbulo inferior izquierdo de 3 y 6 mm (Imagen 216, 218). Superficies pleurales y pericardio sin alteraciones. Corazón de tamaño normal. Grandes vasos mediastínicos de trayecto y calibre conservados. No se observan linfonodos mediastínicos aumentado de tamaño. Esófago distendido con contenido liquido. Esqueleto torácico sin lesiones traumáticas ni infiltrativas evidentes.

IMPRESIÓN:
Pequeños nódulos pulmonares de aspecto indeterminado.